Informe de TC de tórax
Hallazgos: Árbol traqueo-bronquial principal permeable. Escasas bronquiectasias cilíndricas en los lóbulos inferiores. Pulmones sin imágenes de condensación. Bandas atelectásicas bibasales. Pequeños nódulos sólidos subpleurales de 3 mm en el LSD y en segmento basal lateral de LII de aspecto no agresivo. Nódulo en vidrio esmerilado de 8 mm en el segmento apical del lóbulo superior derecho (imagen 66). Leve enfisema paraseptal y centrolobulillar de predominio en lóbulos superiores. Tenue mosaico de perfusión en los lóbulos inferiores. Superficies pleurales y pericardio sin alteraciones. Corazón de tamaño normal. Grandes vasos mediastínicos de trayecto y calibre normales. No se observa linfonodos mediastínicos aumentados de tamaño. Hernia hiatal por deslizamiento, con fondo gástrico ascendido al tórax. Se identifican gruesas calcificaciones en la mama derecha. Cambios degenerativos de la columna dorsal, sin lesiones óseas traumáticas ni infiltrativas. Pequeñas hernias diafragmáticas posteriores con contenido adiposo.
Impresión diagnóstica: Nódulo en vidrio esmerilado del lóbulo superior derecho de naturaleza indeterminada. Se sugiere controlar en 6-12 meses. Enfisema pulmonar. Escasas bronquiectasias cilíndricas en lóbulos inferiores. Hernia hiatal por deslizamiento.